Informe de TC de tórax

Hallazgos:
Árbol tráqueo-bronquial principal permeable. Grandes vasos mediastínicos de trayecto y calibre normal. Pulmones bien insuflados. Presenta un nódulo de 4 mm en LSD (Segmento superior) de aspecto indeterminado. Se observan imágenes periféricas de opacidades en vidrio esmerilado en ambos lóbulos inferiores de predominio izquierdo, asociado a engrosamiento septal y patrón reticular de aspecto inespecífico. No se observa linfonodos mediastínicos aumentados de tamaño. Corazón de tamaño normal. Nefrolitiasis bilateral.

Impresión diagnóstica:
Nódulos de aspecto inespecífico. Enfermedad intersticial cortical leve sin atributos de especificidad. Nefrolitiasis bilateral.